TOMOGRAFÍA COMPUTADA DE TÓRAX
HALLAZGOS: Árbol traqueo-bronquial principal permeable. Sin imágenes de condensación. Dos nódulos pulmonares calcificados en el segmento apical del LSD, de 2 y 4 mm, asociados a retracción pleural, bronquiectasias cilíndricas y bandas parenquimatosas, de aspecto cicatricial. Además se identifica otros pequeños nódulos pulmonares calcificados de hasta 4 mm en el LSD, benignos. Patrón de atenuación en mosaico del lóbulo superior derecho. Quiste pulmonar subpleural de 9 mm en el segmento anterior de lóbulo superior derecho, inespecífico. Atelectasias subsegmentarias en el lóbulo medio. Superficie pericárdica sin alteraciones. Corazón de tamaño normal. Grandes vasos mediastínicos de trayecto y calibre normales. No se observa linfonodos mediastínicos aumentados de tamaño. Esqueleto torácico sin lesiones. Imagen focal hiperdensa de 12 mm parcialmente visible subcapsular en el lóbulo hepático derecho.
IMPRESIÓN: Bronquiectasias, signos de bronquiolitis constrictiva y cambios de aspecto secuelar en el lóbulo superior derecho, posiblemente post TBC.